Tomografía computada de tórax
Descripción de hallazgos: Examen técnicamente adecuado con buena opacificación de la arteria pulmonar y sus ramas, no hay imágenes de tromboembolismo. Corazón de tamaño normal, sin dilatación del ventrículo derecho. Aorta torácica de calibre normal, sin signos de disección ni hematoma. Tráquea y bronquios principales permeables. En el lóbulo inferior izquierdo se observa condensación parcheada asociada a abundantes micronódulos, también presentes conformando focos de menor tamaño en la región central del lóbulo superior izquierdo y lóbulo inferior derecho, además de algunos focos aislados superiores bronquiales en el lóbulo superior derecho. Adenopatías en ambos hilios pulmonares mayor a izquierda, región subcarinal y paratraqueal inferior derecha. No observo derrame pleural ni pericárdico. No observo lesiones óseas destructivas.
Impresión diagnóstica: Examen sin evidencias de tromboembolismo pulmonar. Las opacidades pulmonares descritas asociadas a adenopatías mediastínicas plantean como primera posibilidad un proceso neumónico, dada la coexistencia de micronódulos y adenopatías mediastínicas considerar entre las posibilidades de etiología la tuberculosis.